INFORME DE TC DE TÓRAX
HALLAZGOS: Traqueostomía con extremo distal de la cánula a 45 mm de la carina, en buena ubicación. Árbol traqueobronquial principal permeable. No se identifican imágenes de condensación. Ha aparecido una opacidad nodular en vidrio esmerilado de 8 mm peribroncovascular (imagen de 137) en el segmento posterior del lóbulo superior derecho. Se han resuelto las tenues opacidades peribronquiales nodulares lingulares inferiores. Nódulo ovalado con calcificación parcial del lóbulo superior derecho (imagen 138) de aspecto benigno. Superficies pleurales sin alteraciones. Pericardio fino. Corazón de tamaño normal. Grandes vasos mediastinicos de trayecto habitual. Tronco de la arteria pulmonar de 24 mm de diámetro. Ateromatosis calcificada aórtico-coronaria. No se observan linfonodos mediastínicos mayores de 10 mm. Linfonodo mediastínico hiliar derecho de 9 mm, sin cambios. Espondilosis dorsal, con fractura por aplastamiento del cuerpo vertebral de T5, sin cambios. No se han agregado lesiones de aspecto agresivo esqueleto torácico. En las porciones visibles del abdomen destaca engrosamiento vesicular difuso, inespecífico y sin cambios.
IMPRESIÓN DIAGNÓSTICA: Examen sin evidencia diseminación al tórax de primario conocido. Se ha agregado una pequeña opacidad nodular en vidrio esmerilado en el lóbulo superior derecho indeterminada, pudiera ser de origen inflamatorio. Resolución de las opacidades peribronquiales lingulares de origen inflamatorio. Engrosamiento vesicular difuso inespecífico, sin cambios. Resto del estudio sin nuevos hallazgos.